INFORME DE TC DE TÓRAX

HALLAZGOS:
Vía aérea principal permeable. Tubo traqueal con extremo distal a 37 mm de la carina. El foco condensación del segmento basal posterior del lóbulo inferior izquierdo, actualmente corresponde a densidades nodulares centrolobulillares agrupadas. No se observa derrame pleural. Neumotórax laminar bilateral. Corazón y vasos del mediastino sin cambios. El neumomediastino y el enfisema de partes blandas cervical y pectoral actualmente mínimo. No se observa colecciones mediastínicas Linfonodos mediastínicos de hasta 10 mm. Dos sondas enterales avanzadas a abdomen. Catéter central periférico derecho con extremo distal en vena cava superior. Signos de edema de las partes blandas cervicales inferiores, con líquido laminar intermuscular pretraqueal. El resto del examen sin cambios significativos.